TC de tórax
Descripción de hallazgos: Vía aérea principal permeable. No se observan imágenes de condensación. Nódulo pulmonar sólido de 6 mm en segmento basal posterior del lóbulo inferior derecho y opacidad nodular mal definida en el segmento basal posterior del lóbulo inferior izquierdo de aproximadamente 4 mm, ambos sin variaciones significativas respecto a examen previo. No se observa derrame pleural ni neumotórax. Grandes vasos mediastínicos de calibre conservado, con placas de ateroma parietales aórticas y en troncos supraaórticos. Corazón de tamaño conservado. Linfonodos mediastínicos e hiliares de tamaño normal. Persiste masa sólida en mediastino anterior en la región prevascular, polilobulada, que actualmente mide 19 x 57 mm, de mayor tamaño que en examen previo. Suturas metálicas y cambios post quirúrgicos en esófago distal. Nódulos hipodensos tiroideos izquierdos de hasta 14 mm.
Impresión: Masa mediastínica anterior que puede corresponder a timoma, de mayor tamaño que en examen previo. Nódulos pulmonares bilaterales estables en tamaño. Ateromatosis cálcica aórtica y de troncos supraaórticos. Nódulos tiroideos izquierdos.